Hallazgos: Tráquea y bronquios principales permeables. Aorta y arteria pulmonar permeable, de calibre conservado. Se observa calcificación y engrosamiento hasta 6 mm. del pericardio, asociado a deformación de ambos ventrículos que adquieren una forma tubular, con dilatación de las aurículas, principalmente de la aurícula derecha asociado a reflujo del contraste a vena cava inferior. Tenues opacidades en vidrio esmerilado en el segmento anterior del lóbulo superior derecho. Derrame pleural derecho de moderada cuantía, con densidad cercana al agua, dudoso realce pleural lineal. asociado a atelectasia de segmentos basales de lóbulo inferior. Derrame izquierdo laminar. Se observan algunas atelectasias subsegmentarias basales izquierdas. Numerosos linfonodos mediastínicos menores de 10 mm, con una adenopatía en ventana aortopulmonar que mide 15 mm y paraaórtica derecha de 10 mm.
Impresión: Signos de pericarditis constrictiva e insuficiencia cardiaca. Derrame pleural derecho de moderada cuantía.